INFORME DE TC DE TÓRAX
HALLAZGOS: La raíz aórtica es de calibre normal. Aorta ascendente mide 33 mm., presenta calcificación moderada. El arco aórtico mide 25 mm., presenta placas de ateroma mixtas de superficie irregular. La aorta descendente, en sus dos tercios proximales es de calibre normal, de 19 mm., con calcificación moderada, en su tercio distal presenta aneurisma fusiforme, con un diámetro máximo de 30 mm. A nivel de la unión tóraco abdominal mide 21 mm. Arterias coronarias de origen habitual, permeables en segmentos proximales. Corazón aumentado de tamaño, con dilatación del ventrículo izquierdo. Arteria pulmonar dilatada hasta 38 mm. a nivel del tronco. La ramificación de los troncos supraaórticos es convencional, con adecuada permeabilidad de subclavia derecha, y ambas carótidas comunes, la arteria subclavia izquierda presenta una gruesa placa ateromatosa no calcificada en su origen que no estenosa significativamente en lumen, posteriormente de origen a la mamaria interna y vertebral izquierdas, y rama torácica lateral, posteriormente no se observa representación de arteria subclavia distal ni axilar, compatible con oclusión crónica. Adenopatías mediastínicas para-traqueales inferiores y subcarinales. Tráquea tortuosa, con una leve estenosis subglótica, de aproximadamente un 30% de lumen, bronquios principales permeables. Alteración difusa de la arquitectura pulmonar caracterizada por opacidades reticulares, y en vidrio esmerilado, de predominio en los lóbulos superiores asociadas a escasas imágenes quísticas y algunas zonas lobulares de atrapamiento aéreo. No hay derrame pleural ni derrame pericárdico. Hemangiomas en cuerpos vertebrales dorsales.
IMPRESIÓN: Moderada ateromatosis de la aorta torácica, falta de representación con aspecto de una oclusión crónica de la subclavia izquierda distal. Cardiomegalia. Dilatación del ventrículo izquierdo. Adenopatías mediastínicas. Enfermedad pulmonar difusa con abundante fibrosis, y patrón sugerente de neumonía intersticial por hipersensibilidad en etapa crónica. Leve estenosis de la tráquea subglótica. Signos de hipertensión pulmonar.